Informe de TC de tórax

Descripción de hallazgos:
Árbol traqueo-bronquial principal permeable. Pulmones adecuadamente insuflados, sin imágenes de condensación ni nódulos mayores a 5 mm de diámetro. Pequeño linfonodo intrapulmonar de 5 mm de diámetro en el segmento basal lateral izquierdo. Superficies pleurales y pericardio sin alteraciones. Corazón de tamaño normal. Grandes vasos mediastínicos de trayecto y calibre normales. Tronco de la arteria pulmonar de 27 mm de diámetro. No se observan linfonodos mediastínicos aumentados de tamaño. Esqueleto torácico con cambios degenerativos.

Impresión diagnóstica:
Examen sin hallazgos patológicos significativos.